Descripción de hallazgos: Adecuado contraste de la arteria pulmonar y sus ramas, sin defectos de llene sugerente de trombos. Tronco arterial pulmonar de calibre normal. Corazón de tamaño normal, no se observa derrame pericárdico. Moderado derrame pleural izquierdo, con densidad de liquido, sin signos de loculación. Determina atelectasia completa del lóbulo inferior izquierdo y parte de la língula. Atelectasia segmentaria basal derecha. No se observa adenopatías mediastínicas. Pequeñas adenopatías intercostales izquierdas bajas. Algunos linfonodos retrocrurales derecho de 7 mm. Vía aérea principal permeable. No se observa focos de condensación ni nódulos de carácter sospechoso. Cambios de aspecto postquirúrgico en el riñón izquierdo, el parénquima remanente renal izquierdo presenta escaso contraste en adquisición tardía, se acompaña de una colección líquida de aproximadamente 71 mm en su eje mayor, con algunas burbuja de gas y líquido laminar perirrenal, que impresiona comunicado con el derrame pleural antes descrito. Arteria renal izquierda permeable. No se observa lesiones óseas destructivas. Signos de espondiloartropatía tipo espondilitis anquilosante.
Impresión: Sin evidencia de tromboembolismo pulmonar. Moderado derrame pleural izquierdo, que dado los antecedentes clínicos, puede corresponder a urotórax. Cambios de aspecto postquirúrgico renales izquierdos, con colección líquida adyacente y signos de isquemia renal. Atelectasia del lóbulo inferior izquierdo y parcial de la língula.